Informe de TC de tórax
Antecedentes: Tos. Inmunosuprimida. Obs neumonía.
Hallazgos: Tráquea y bronquios permeables. No se observan focos de condensación. Opacidad nodular de 8 mm en el lóbulo inferior izquierdo de aspecto benigno (imagen 173) No se observa derrame pleural. Aorta torácica y arteria pulmonar de calibre conservado. Escasas placas de calcio en la pared aórtica y en arterias coronarias. Corazón de tamaño normal. No se observan adenopatías hiliares o mediastínicas. Linfonodos cervicales inferiores y axilares normales. Estructura ósea sin lesiones destructivas o infiltrativas. En la pared torácica no se observa aumento de las partes blandas.
Impresión diagnóstica: Examen sin hallazgos sugerentes de un compromiso infeccioso en el tórax.